Informe de TC de tórax

Hallazgos:
Árbol traqueo bronquial principal permeable. No se identifican imágenes de condensación. Opacidad en vidrio esmerilado periférica en el segmento apicoposterior del lóbulo superior izquierdo, sin cambios. Los nódulos pulmonares descritos en examen previo no han presentado cambios significativos. Se identifican a nivel del segmento apical del LSD de 4 mm (Img 27)y dos nódulos en el segmento basal anterior del LID de 6 mm (Img 90) y de 5 mm, este último adyacente a la superficie del diafragma (Img. 103) Imágenes nodulares en vidrio esmerilado en segmentos basal antero-medial y superior del LII de 3 mm (Img 75 y 60), segmento lateral del LM de 9 mm (Img 68) y segmento apico-posterior del LSI de igual diámetro (Img 40), sin cambios respecto a estudio previo. No han aparecido otras lesiones nodulares de aspecto sospechoso. No se observa derrame pleural. Corazón de tamaño normal. Grandes vasos mediastínicos de calibre y trayecto normales. Calcificaciones parietales aórticas. No se observan linfonodos mediastínicos aumentados de tamaño. Esqueleto torácico sin lesiones óseas de aspecto agresivo. Pequeño foco de enostosis a nivel del séptimo arco costal posterior derecho, de 10 mm, sin cambios respecto a estudio previo.

Impresión diagnóstica:
Nódulos pulmonares bilaterales estables. Ateromatosis aórtica.